Informe de TC de tórax
Descripción de hallazgos: Vía aérea principal permeable. No se observa imágenes de condensación. No se observa derrame pleural ni neumotórax. Grandes vasos mediastínicos de trayecto y calibre normales. Corazón de tamaño normal. Linfonodos mediastínicos e hiliares de tamaño normal.
Impresión: Examen sin evidencias de diseminación intratorácica de enfermedad de base.